TC de tórax
Hallazgos: Ascenso del hemidiafragma derecho. Vía aérea principal permeable. Leve engrosamiento de paredes bronquiales. No se observa imágenes de condensación. Pequeños focos fibróticos peribroncovasculares en el lóbulo medio y segmento basal medial del lóbulo inferior izquierdo. Dos nódulos de 4 mm. en segmento medial de lóbulo medio. Nódulos sólidos de hasta 7 mm. en segmento basal antero-medial de lóbulo inferior izquierdo. Nódulos menores de 3 mm. en lóbulo superior izquierdo. No se observa derrame pleural ni neumotórax. Aorta torácica permeable y de calibre normal, con placas de ateromas parietales calcificadas. El tronco de la arteria pulmonar mide hasta 31 mm. Drenaje venoso pulmonar anómalo de vena del segmento anterior del lóbulo superior derecho.a vena cava superior Corazón de tamaño conservado. Calcificaciones en arterias coronarias. Leve cantidad de líquido pericárdico. Pequeña hernia hiatal por deslizamiento. Linfonodos hiliares izquierdos de hasta 7 mm. Linfonodos mediastínicos de tamaño normal.
Impresión: Nódulos pulmonares bilaterales de naturaleza indeterminada. Pequeños focos fibróticos pulmonares bilaterales peribroncovasculares. Leve aumento de calibre de la arteria pulmonar que puede traducir hipertensión pulmonar. Drenaje venoso pulmonar anómalo parcial derecho. Linfonodos hiliares izquierdos aumentados de tamaño. Ateromatosis cálcica aórtica y de arterias coronarias.